INFORME DE TC DE TÓRAX
HALLAZGOS: Árbol traqueo-bronquial principal permeable. Opacidades en vidrio esmerilado y focos de condensación bilaterales de predominio peribroncovascular, central y en mayor cuantía hacia ambos lóbulos inferiores, lóbulo medio y língula. Superficies pleurales y pericardio sin alteraciones. Cardiomegalia. Calcificaciones de paredes aórtica, del origen de los troncos supraaórticos y de arterias coronarias. Adenopatía paratraqueal inferior derecha de 12 mm. Tronco de la arteria pulmonar de 34 mm. Resto de grandes vasos mediastínicos de trayecto y calibre normales. Esqueleto torácico sin lesiones traumáticas ni infiltrativas evidentes. Calcificaciones en relación al lóbulo derecho de la tiroides.
IMPRESIÓN: Opacidades en vidrio esmerilado y focos de condensación bilaterales. Dentro del diagnóstico diferencial considerar hemorragia alveolar , parece menos posible la presencia de pneumocystis jiroveci. Cardiomegalia a expensas de cavidades izquierdas. Ateromatosis aórtica, del origen de los troncos supraaórticos y de arterias coronarias. Adenopatía paratraqueal inferior derecha. Aumento del calibre de la arteria pulmonar. Calcificaciones en relación al lóbulo derecho de la tiroides.